TC de tórax

Hallazgos:
Árbol traqueo-bronquial principal permeable. Pulmones hipoinsuflados, con artefacto de movimiento, se identifica engrosamiento septal de predominio basal. Opacidades reticulares en la língula y focos de relleno alveolar basales derechos. Atelectasia lobar superior derecho y parcial del lóbulo inferior derecho e izquierdo, se asocian a derrame bilateral leve a izquierda y extenso a derecha, el cual impresiona loculado en su aspecto anterior. Mínimo derrame pericárdico. Cardiomegalia, con calcificaciones coronarias. Grandes vasos mediastínicos de trayecto y calibre normales. Ateromatosis aórtica y de troncos supraaórticos. No se observan linfonodos mediastínicos aumentados de tamaño Esqueleto torácico sin lesiones. Incidentalmente se identifica hígado disminuido de tamaño y bordes nodulares, baxo de tamaño conservado y un quiste renal izquierdo.

Impresión:
Focos de relleno alveolar basales derechos y lingulares, de probable origen inflamatorio /Infeccioso, asociado a extenso derrame pleural, mayor a derecha, con signos de organización. Atelectasia lobar superior derecha y parcial del lóbulo inferior derecho e izquierdo. Signos de congestión pulmonar. Mínimo derrame pericárdico. Signos de daño hepático crónico. Quiste renal izquierdo no caracterizable en este estudio no dirigido.